TOMOGRAFÍA COMPUTADA DE TÓRAX
HALLAZGOS: Moderado neumotórax derecho, que se estima en aproximadamente un 30%. En el parénquima pulmonar no se demuestra imágenes de bulas subpleurales. Arbol traqueo bronquial principal permeable. Grandes vasos mediastínicos de calibre y configuración normal. Corazón de tamaño normal. Pericardio fino. No hay derrame pleural. Hay un leve desplazamiento de las estructuras mediastínicas hacia la izquierda.
IMPRESIÓN: Moderado neumotórax derecho.